HALLAZGOS: Examen técnicamente adecuado, con buena opacificación de la arteria pulmonar y sus ramas. No se observan defectos de llene en el árbol arterial pulmonar compatibles con trombos. Tronco de la arteria pulmonar de 26 mm de diámetro. Cámaras cardiacas de tamaño conservado, con relación VD/VI < 1. Grandes vasos mediastínicos sin alteraciones. Linfonodos paratraqueales inferiores derechas, subcarinales e hiliares bilaterales de hasta 14 mm. Persiste derrame pleural tabicado izquierdo, compuesto de tres lóculos que han aumentado de tamaño, en especial el del aspecto posterobasal derecho, que en el presente control tiene un volumen de 540cc (antes 110cc). Destaca en el presente control mayor realce se las hojas pleurales. Derrame pleural izquierdo de menor tamaño en relación al estudio previo. Se mantienen condensaciones atelectasicas parciales de lóbulo medio e inferiores, mayor a derecha.
IMPRESIÓN: Examen sin evidencias de tromboembolismo pulmonar. Derrame pleural derecho tabicado, con tres lóculos de mayor tamaño en comparación al estudio anterior. Condensaciones atelectásicas del lóbulo medio y basales.